Informe de TC de tórax
Hallazgos: Ha aumentado el componente de condensación en el lóbulo inferior izquierdo. No es posible precisar con este método si corresponde a aumento de la masa neoplásica o fenómenos de atelectasia. Derrame pleural loculado izquierdo , sin variación significativa en comparación a examen previo. Signos de linfangitis en el pulmon izquierdo sin variaciones. Nódulos pulmonares derechos, menores de 5 mm, sin variación. Adenopatías axilares izquierdas, mediastínicas y paracardiacas, la mayor de las cuales mide 18 mm y se ubica en region axilar izquierda. Grandes vasos mediastínicos de trayecto y calibre normal. Corazón de tamaño normal.
Impresión: Control Ca pulmonar, con discreto aumento del componente de condensación del lóbulo inferior izquierdo.